Informe de TC de tórax

Hallazgos:
Tráquea y bronquios permeables, de calibre conservado. En el parénquima pulmonar se observan nódulos y opacidades nodulares bilaterales, algunas con atenuación en vidrio esmerilado, la mayor de las cuales se ubica en la língula adyacente a la cisura que mide 7 mm No se observan focos de condensación. Superficies pleurales normales. Grandes vasos mediastínicos de trayecto y calibre conservados. Corazón de tamaño normal. Pericardio sin alteraciones. Linfonodo mediastínico posterior derecho adyacente a la aorta descendente aumentado de tamaño, de 11 mm de diámetro menor. Adenopatía cervical inferior izquierda de 8 mm de diámetro menor. Imágenes escleróticas de contornos geográficos en cuerpos vertebrales dorsales inferiores, inespecíficas.

Impresión diagnóstica:
Nódulos y opacidades nodulares bilaterales, algunas de ellas en vidrio esmerilado, que pueden ser de naturaleza neoplásica. Adenopatías mediastínica posterior y cervical inferior izquierda.